TC de tórax

Hallazgos:
Examen técnicamente adecuado, con buena opacificación de la arteria pulmonar y sus ramas. Defecto de llene central en rama subsegmentaria del segmento basal posterior del LII, compatible con trombo. Tronco de la arteria pulmonar de 24 mm de diámetro. Aorta torácica de calibre normal. Origen en arco aórtico de la arteria vertebral izquierda. Cámaras cardiacas de tamaño conservado, con relación VD/VI < 1. No se observan linfonodos mediastínicos aumentados de tamaño. Superficies pleurales y pericardio sin alteraciones. Árbol traqueo-bronquial principal permeable. Tenues opacidades en vidrio esmerilado peribroncovasculares y periféricas en todos los lóbulos pulmonares. Atelectasia parcial de lóbulos inferiores. Esqueleto torácico sin lesiones de aspecto agresivo.

Impresión diagnóstica:
Tromboembolismo pulmonar subsegmentario basal posterior izquierdo, de aspecto agudo y sin signos de sobrecarga derecha. Hallazgos pulmonares indeterminados para neumonía COVID-19.